TC de tórax

Descripción de hallazgos:
Árbol traqueobronquial permeable. Opacidades en vidrio esmerilado difusas bilaterales de predominio en lóbulos superiores con algunas zonas condensantes de distribución peribroncovascular y bandas subpleurales con bronquiectasias por traación. Atelectasias subsegmentarias bibasales. Superficies pleurales y pericardio sin alteraciones. No se observan defectos de llene en el árbol arterial pulmonar compatible con trombos. Corazón de tamaño normal. Relación V/D conservada. Tronco de la pulmonar mide 29mm. Grandes vasos mediastínicos de trayecto y calibre normales. Adenopatías axilares izquierdas . No observo linfonodos mediastinicos aumentados de tamaño.

Impresión diagnóstica:
Numerosos focos de vidrio esmerilado y consolidación en lóbulos superiores. En el contexto epidemiológico considerar la posibilidad de neumonía por COVID. (patrón indeterminado). En el diagnóstio diferencial se debe incluir la posibilidad de toxicidad pulmonar por drogas.